Informe de TC de tórax
Descripción de hallazgos: Persiste el engrosamiento pericárdico localizado que compromete el surco atrio ventricular izquierdo y la pared libre del VI, no calcificado, de hasta 6 mm de espesor. El resto del pericardio se observa de espesor conservado. Dilatación del tronco de arteria pulmonar, mide 40 mm. Disminución brusca de calibre y ausencia de representación de las ramas segmentarias de la arteria para el lóbulo inferior derecho. El resto de las ramas de la arteria pulmonar muestran adecuada permeabilidad. Aorta torácica de calibre normal, sin calcificaciones. Corazón aumentado de tamaño, a expensas del crecimiento de la aurícula derecha y en menor magnitud de la izquierda. Prótesis valvular tricuspídea. Superficies pleurales sin alteraciones, no se observa derrame pleural. Tráquea y bronquios principales permeables. Atelectasias basales. No se observan imágenes de condensación ni nódulos sospechosos mayores de 4 mm. No hay signos de edema pulmonar. Linfonodos mediastínicos menores de 10 mm, sin cambios significativos. Incidentalmente se observan colaterales transpleurales sistémico-pulmonares ramas de arteria frénica derecha en base derecha. Vena cava inferior y venas hepáticas aumentadas de calibre. Suturas metálicas de esternotomía en línea media, continuas. Marcapasos en epigastrio, con electrodos epicárdicos.
Impresión: Engrosamiento pericardico localizado, sin cambios al comparar con estudio anterior. Cardiomegalia con crecimiento de aurícula derecha e izquierda, también sin variaciones. TEP crónico. Signos de hipertensión pulmonar.